Tomografía computada de tórax
Hallazgos: Tráquea de trayecto angulado, con una área de disminución significativa del calibre a nivel proximal de 6 x 18 mm aproximadamente. Múltiples bronquiectasias quísticas y calcificaciones parenquimatosas, con atelectasias completas del campo pulmonar izquierdo y del lóbulo superior derecho, y parcial del lóbulo medio, de aspecto secuelar. Hiperinsuflación compensatoria del lóbulo inferior derecho y parte del lóbulo medio, con desplazamiento del mediastino hacia la izquierda. Ascenso de cúpula diafragmática izquierda. Patrón de atenuación en mosaico, con áreas de menor densidad que presentan disminución del calibre vascular. Se asocia engrosamiento de los bronquios de los segmentos ventilados e imágenes de impactación mucosa de la vía aérea distal, algo más abundantes en lóbulo medio. No se identifican focos de condensación. No se observa derrame pleural. Leve derrame pericárdico. Marcada desviación del corazón hacia la pared anterior izquierda del tórax. Tronco de la arteria pulmonar y ramas principales dilatadas, el tronco mide 41 mm. Aorta con algunas placas de ateroma calcificadas al igual que los troncos vasculares supraaórticos. No se identifican adenopatías en mediastino. Esófago con leve dilatación en tercio medio. Asimetría del la caja torácica con leve inclinación esternal y angulación condral anterior izquierda. Duplicación costal izquierda. No se identifican lesiones óseas destructivas. Como hallazgo incidental se observa edema difuso perivesicular asociado a engrosamiento parietal de la vesícula biliar.
Impresión diagnóstica: Múltiples bronquiectasias quísticas, con atelectasia completa pulmonar izquierda y del lóbulo superior derecho de aspecto secuelar. Hiperinsuflación compensatoria lóbulo inferior derecho y parcial del lóbulo medio, con signos de bronquiolitis constrictiva. Dilatación de la arteria pulmonar, sugerente de hipertensión pulmonar. Leve derrame pericárdico. Ateromatosis aórtica y de troncos supraaórticos. Importante angulación traqueal, con un área de significativo menor calibre. Signos de colecistitis aguda en evolución.